Hallazgos: Árbol tráqueo-bronquial principal permeable. Extensas opacidades reticulares de predominio basal y periférico, asociado a escasas áreas de panalización, y abundantes bronquiectasias y bronquioloectasias por tracción, con algunas areas de vidrio esmerilado. Se han resuelto las imágenes de condensación multifocales presentes en estudio previo. No se observa derrame pleural. Grandes vasos mediastínicos de trayecto y calibre normal. Ateromatosis aórtica y de arterias coronarias. Calcificaciones en el plano valvular aórtico. Adenopatías mediastínicas en ubicación, paratraqueal superior derecha, paratraqueal inferior bilaterales, y mediastínicas superiores, sin variación significativa. Corazón de tamaño normal. Cambios degenerativos en columna dorsal.
Impresión: Resolución de los múltiples focos de consolidación bilaterales, compatible con evolución satisfactoria de neumonía organizada. Enfermedad pulmonar difusa fibrotica en patrón de posible UIP. Adenopatías mediastínicas que pueden estar en el contexto de patología de base. Signos de valvulopatia aortica. Ateromatosis aórtica y de arterias coronarias.